Informe de TC de tórax

Hallazgos:
Examen técnicamente adecuado, con buena opacificación de la arteria pulmonar y sus ramas. Se identifica un defecto de llene subsegmentario en el segmento basal lateral del lóbulo inferior derecho, compatible con trombo. No se observan otros defectos de llene en el árbol arterial pulmonar compatibles con trombos. Tronco de la arteria pulmonar de 21 mm de diámetro. Cámaras cardiacas de tamaño conservado, con relación VD/VI < 1. Grandes vasos mediastínicos sin alteraciones. No se observan linfonodos mediastínicos aumentados de tamaño. Superficies pleurales y pericardio sin alteraciones. Árbol traqueo-bronquial principal permeable. Pulmones adecuadamente insuflados, sin imágenes de condensación ni nódulos. Esqueleto torácico sin lesiones.

Impresión diagnóstica:
Tromboembolismo pulmonar agudo subsegmentario basal derecho, sin signos de sobrecarga ventricular derecha.